HALLAZGOS: Árbol traqueo-bronquial principal permeable. Cicatriz pleuropulmonar apical derecha con pequeños nódulos calcificado, bandas parenquimatosas y leve dilatación bronquiolar, visible en radiografía de tórax previa. Nódulos pulmonares calcificados de hasta 7 mm en el segmento superior del lóbulo inferior derecho, benignos. No se observa nódulos sospechosos. Leve enfisema pulmonar paraseptal y centrolobulillar. No se identifica focos de condensación, derrame pleural ni neumotórax. Corazón de tamaño normal. Pericardio sin alteraciones Grandes vasos mediastínicos de trayecto y calibre normales. No se observa linfonodos mediastínicos aumentados de tamaño. Esqueleto torácico sin lesiones traumáticas ni infiltrativas evidentes.
IMPRESIÓN: Cambios cicatriciales pleuropulmonares apicales derechos. Leve enfisema pulmonar.